Tomografía computada de tórax
Hallazgos: Árbol tráqueo-bronquial principal permeable. Grandes vasos mediastínicos de trayecto y calibre normal. Pulmones bien insuflados, con tenues opacidades parcialmente definidas en vidrio esmerilado, en lóbulo medio y superior derechos. Nódulos sólido de 4mm en segmento basal lateral derecho. No se observa derrame pleural. Linfonodos axilares, cervicales y pretraqueales de hasta 8mm. Corazón de tamaño normal.
Impresión: Opacidades descritas pueden estar en contexto de un proceso infeccioso. Nódulo pulmonar izquierdo de naturaleza indeterminada.